TC de tórax
Hallazgos: Vía aérea principal permeable. No se observa imágenes de condensación. Persisten las pequeñas imágenes nodulares pulmonares menores de 4 mm descritas previamente, sin cambios. No se observa derrame pleural. Grandes vasos mediastínicos de calibre conservado, con algunas placas de ateroma parietales aórticas. Corazón de tamaño normal. Linfonodos mediastínicos e hiliares derechos menores de 10 mm. Linfonodo paracardiaco derecho de 4 mm sin cambios. Nódulo parcialmente calcificado mamario izquierdo de aproximadamente 10 mm, ya visible en estudios previos.
Impresión diagnóstica: Examen sin variaciones respecto a estudio de 2012.